TC DE TÓRAX
HALLAZGOS: Adecuada opacificación de la arteria pulmonar y sus ramas principales. Dilatación y defectos de llene endoluminales centrales para los segmentos lateral del lóbulo medio, basales del lóbulo inferior derecho, anterior del lóbulo superior derecho, basales ántero-medial y lateral del lóbulo inferior izquierdo y subsegmentarias apicales de lóbulo superior derecho, compatibles con trombos. Corazón de tamaño normal. Relación ventrículo derecho - ventrículo izquierdo menor a uno. Tronco de la arteria pulmonar mide 27 mm de calibre. Aorta de calibre normal. Tráquea y bronquios principales permeables. En el lóbulo inferior derecho se identifica dos focos de relleno alveolar de base pleural rodeados de un halo en vidrio esmerilado, con vértice hacia el hilio pulmonar. No se identifica nódulos pulmonares sospechosos. Pleura y pericardio sin alteraciones. No se identifica linfonodos mediastínicos mayores a 10 mm. No se observa lesiones óseas destructivas. Imágenes focales hepáticas hipodensas de 9 mm en segmento IV A y de 8 mm en el segmento VI.
IMPRESIÓN DIAGNÓSTICA: Tromboembolismo pulmonar agudo bilateral de ramas segmentarias sin signos de sobrecarga del ventrículo derecho. Focos de relleno alveolar del lóbulo inferior derecho, que pueden corresponder a infarto - hemorragia pulmonar.